Informe de TC de tórax

Hallazgos:
Árbol tráqueo-bronquial principal permeable, con una formación nodular con densidad de partes blandas, de 10mm en el tercio proximal del lumen traqueal, que no determina una estenosis significativa de la columna aérea. Grandes vasos mediastínicos de trayecto y calibre normales. Catéter venoso subclavio derecho con extremo en vena cava superior. Subclavia derecha aberrante, con trayecto retroesofágico. Múltiples placas ateromatosas aórticas, con mínimos signos de ulceración multisegmentaria El tronco de la arteria pulmonar mide 19mm. Pulmones hipoinsuflados, con condensación y atelectasia completa del lóbulo inferior derecho. Opacidades en vidrio esmerilado, mal definidas en língula. Leve derrame pleural izquierdo y moderado hidroneumotorax derecho, sin signos de tabicación. Tubo de drenaje pleural bien situado, ingresando por 6° espacio intercostal derecho, con extremo en región posterosuperior de la cavidad pleural, en relación con el derrame y el neumotórax. No se observa linfonodos mediastínicos aumentados de tamaño. Corazón de tamaño normal. Calcificación de arterias coronarias. Esqueleto torácico sin lesiones sospechosas.

Impresión diagnóstica:
Leve a moderado hidroneumotórax derecho. Condensación y atelectasia del LID asociado. Opacidades pulmonares izquierdas en vidrio esmerilado, de características inespecíficas. Leve derrame pleural izquierdo. Ateromatosis aorto-coronaria.